Hallazgos: Clips quirúrgicos en el hilio del LM. Resto de vía aérea central permeable. Focos de condensación parcheados y periféricos en segmento apicoposterior del LSI y língula y foco de condensación peribroncovascular en el LII. Atelectasia parcial de lóbulos inferiores, mayor a derecha. Leve engrosamiento septal del pulmón derecho, posiblemente por edema. Leve neumotórax derecho, con burbujas de gas subpulmonares en el lecho quirúrgico, impresionan en contexto post operatorio. Derrame pleural derecho de moderada cuantía, con densidad de agua, presenta lóculos tercio superior, con algunas burbujas de gas, sin realce significativo de las hojas pleurales, aumento de atenuación del tejido adiposo adyacente ni neumomediastino. Derrame pleural izquierdo leve, no loculado. Tubo de drenaje con extremo distal en el aspecto posterior de la cavidad pleural derecha, a la altura del segundo espacio intercostal. Corazón de tamaño normal. No se observa derrame pericárdico. Grandes vasos mediastínicos permeables y de calibre normal. No se observan linfonodos mediastínicos aumentados de tamaño. Esqueleto torácico sin lesiones de aspecto agresivo.
Impresión: Neumonía multifocal izquierda. Derrame pleural derecho de moderada cuantía, loculado. Derrame pleural izquierdo de leve cuantía. Atelectasia parcial de lóbulos inferiores.